Informe de TC de tórax
Descripción de hallazgos: Árbol tráqueo-bronquial principal permeable. Grandes vasos mediastínicos de trayecto y calibre normal. Ateromatosis aórtica y de arterias coronarias. Calcificación aislada en velo valvular aórtico. Pulmones bien insuflados, sin sombras de condensación. Nódulo de 5 mm en el segmento lateral del lóbulo inferior izquierdo. Nódulos subpleurales de menos de 2 mm en el lóbulo superior derecho. Granuloma calcificado en el lóbulo superior izquierdo. Aumento de densidad en vidrio esmerilado periférico en ambos lóbulos inferiores. Enfisema centrolobulillar y paraseptal con predominio en lóbulos superiores, además de algunas bulas subpleurales. No se observa derrame pleural. Linfonodos mediastínicos de menos de 10 mm de diámetro menor. Corazón de tamaño normal. Exostosis en el cuarto arco costal derecho Nódulo tiroideo derecho de 15 x 20 mm. Nódulo suprarrenal izquierdo de 3.1 cm. con aspecto de un adenoma.
Impresión diagnóstica: Enfisema centrolobulillar y paraseptal en lóbulos superiores. Las opacidades en vidrio esmerilado posiblemente se encuentran en el contexto de enfermedad intersticial asociada al tabaco. Pequeños nódulos pulmonares de aspecto indeterminado. Nódulo tiroideo derecho. Adenoma suprarrenal.